Hallazgos: Árbol tráqueo bronquial principal permeable. Grandes vasos mediastínicos de trayecto y calibre normal. Placas calcificadas en paredes aórticas. A nivel del lóbulo superior derecho y en el segmento superior del lóbulo inferior derecho se observa algunas opacidades nodulares con tenue área en vidrio esmerilado asociado a algunas imágenes en “árbol en brote”. Banda aletectásica basal derecha. Nódulo pulmonar de 9 mm en relación a la cisura mayor sin cambios respecto a examen previo. Nódulo de 7 mm en el segmento apical del lóbulo superior derecho. Nódulo de 5 mm en el segmento superior del lóbulo inferior derecho. Nódulo de 4 mm en relación a la cisura menor. Nódulo pulmonar de 4 mm en el segmento ápico posterior del lóbulo superior izquierdo. No se observan linfonodos mediastínicos aumentados de tamaño. No se observa derrame pleural ni neumotórax. Corazón de tamaño normal. En ventana ósea se observa una lesión expansiva del arco posterior de la octava costilla izquierda, sin cambios respecto a examen previo. Rasgo de fractura con signos de consolidación a nivel de la sexta costilla izquierda. Fractura de la plataforma vertebral superior de T12.
Impresión: Las alteraciones descritas a nivel pulmonar impresionan corresponder a una bronquiolitis infecciosa. Nódulos pulmonares de características indeterminadas. Lesiones óseas compatibles con enfermedad de base.